INFORME DE TC DE TÓRAX

HALLAZGOS:
Árbol traqueo bronquial principal permeable, leve disminución del calibre de la tráquea a nivel cervical asociada a cambios postquirurgicos. En el parénquima pulmonar se observan bandas atelectásicas en ambos lóbulos inferiores, no se demostró nódulos ni masas pulmonares. En el mediastino no se ve adenopatías. Aorta y arteria pulmonar son de calibre normal. Corazón de tamaño normal. No hay alteraciones pericárdicas. Linfonodos calcificados en el hilio pulmonar derecho.

IMPRESIÓN:
Sin evidencia de extensión intratorácica de su enfermedad de base.